INFORME DE TC DE TÓRAX

DESCRIPCIÓN DE HALLAZGOS:
Tráquea y bronquios principales permeables. Pulmones de volumen y arquitectura normal, opacidad nodular mal delimitada de 6 mm en el LM (imagen 75), nódulo de 4 mm en LM (imagen 78). Corazón y vasos mediastino de calibre y trayecto normal, leve engrosamiento y realce del pericardio especialmente hacía anterior, sin derrame significativo. Adenopatías axilares bilaterales no confluentes, de hasta 15 mm. Mínimo derrame pleural izquierdo.

IMPRESIÓN DIAGNÓSTICA:
Hallazgos sugerente de pericarditis. Adenopatías axilares. Mínimo derrame pleural izquierdo. Pequeños nódulos pulmonares indeterminados.